Tomografía computada de tórax
Hallazgos: Se compara con placa impresa de tomografía previa del año 2009. No se aprecia cambios significativos en el compromiso pulmonar, caracterizado fundamentalmente por densidades reticulares y bronquiolectasias por tracción de distribución periférica y con gradiente cráneo caudal. No se observa panalización como elemento predominante. No se observa patrón en mosaico ni densidades centro lobulillares. Abundantes placas calcificadas en las paredes aórticas. Tronco en la arteria pulmonar dentro de rangos normales. En mediastino medio se observan linfonodos mediastinicos discretamente aumentados de tamaño. Cámaras cardíacas de tamaño dentro de rangos normales. El árbol tráqueo bronquial principal se observa permeable.
Impresión: Los hallazgos descritos son compatibles con enfermedad pulmonar difusa con elementos de fibrosis, compatible con UIP o NSIP fibrosa (y por lo tanto, incluye la alveolitis extrínseca dentro de las posibilidades).